Tomografía computada de tórax

Hallazgos:
By pass entre aorta torácica ascendente y aorta torácica descendente permeable, sin cambios respecto a examen anterior. Ramas principales de aorta torácica permeables. Persiste imagen compatible con psudoaneurisma, ubicada posterior a la aorta descendente, 10mm por sobre el by pass aórtico, de 12 mm, sin cambios significativos. El segmento de la aorta torácica descendente comprendido entre arco aórtico y by pass se observa con extensa calcificación parietal y disminución de calibre. Árbol traqueo bronquial permeable. Se observan algunas bandas atelectásicas en base pulmonar izquierda. No se observan focos de condensación ni derrame pleural. Masa tiroidea derecha, con algunas calcificaciones.

Impresión:
Control de coartación aórtica operada con by pass interaorta ascendente y descendente, permeable. Pequeño pseudoaneurisma aórtico sin cambios respecto a examen previo. Masa tiroidea derecha que se sugiere evaluar con ecografía tiroidea.